Hallazgos:
Tubo traqueal bien situado. Tráquea y bronquios permeables. Engrosamiento de paredes bronquiales de las regiones centrales de contorno liso, con aspecto de cambios inflamatorios. Disminución de volumen y densidades lineales de aspecto cicatricial en el segmento ápico posterior del lóbulo superior izquierdo. Moderado compromiso enfisematoso pulmonar centro lobulillar mayor en las regiones superiores de ambos pulmones. No se visualizan nódulos pulmonares. Bandas lineales de aspecto atelectásico basal izquierdo. Leve condensación sub pleural en el lóbulo inferior izquierdo. Condensación y disminución de volumen en los segmentos posterior y lateral del lóbulo inferior derecho asociado a leve derrame pleural, sin evidencias de loculación de este. No se observan hallazgos que sugieran la presencia de una masa a este nivel. Grandes vasos de configuración y calibre normal. Calcificaciones parietales aórticas y en arterias coronarias. Corazón de tamaño normal. No se observan linfonodos hiliares o mediastínicos aumentados de tamaño. Glándulas supra renales normales.

Impresión diagnóstica:
Moderado enfisema pulmonar. Leve condensación basal izquierda. Condensación y disminución de volumen en el lóbulo inferior derecho asociado a leve derrame pleural. Ateromatosis aórtica y de arterias coronarias.